Informe de TC de tórax
Hallazgos: Árbol traqueo-bronquial principal permeable. Se observan escasas áreas en vidrio esmerilado y retículo intralobulillar de distribución periférica en el lóbulo medio - língula y lóbulos inferiores, comprometiendo menos del 5% de los campos pulmonares (estimación visual). No se identifican focos de condensación, bronquiectasias por tracción ni panal. Nódulos pericisurales y adyacentes a las superficies pleurales, de morfología poligonal, el mayor de 6 mm en la cisura mayor derecha (imagen 156) que probablemente correspondan a linfonodos intrapulmonares. No se observa nódulos de morfología sospechosa. Finas bandas atelectásicas en el segmento medial del lóbulo medio. No hay presencia de derrame pleural ni neumotórax. Grandes vasos mediastínicos de calibre conservado. El tronco de la arteria pulmonar mide 26 mm. Corazón de tamaño normal. Leve ateromatosis coronaria. Densa calcificación paracardíaca izquierda de 6 mm, inespecífica. No se aprecian adenopatías hiliares, mediastínicas ni axilares. Esqueleto torácico visible sin alteraciones traumáticas ni destructivas.
Impresión: Enfermedad pulmonar difusa no fibrosante de escasa profusión, con patrón indeterminado